Tomografía computada de tórax

Hallazgos:
Árbol traqueo-bronquial principal permeable, con escasas secreciones en la tráquea. Tubo endotraqueal con extremo distal a 48 mm de la carina. Foco periférico de condensación - atelectasia basal izquierda. Atelectasias subsegmentarias bibasales. No se identifica nódulos sospechosos. Superficies pleurales y pericardio sin alteraciones. Corazón de tamaño normal. Grandes vasos mediastínicos de trayecto y calibre normales. Catéteres venosos yugulares bilaterales con extremos distales en aurícula derecha. No se observan linfonodos mediastínicos aumentados de tamaño. Esqueleto torácico sin lesiones traumáticas ni infiltrativas evidentes. Nódulo hipodenso de 5 mm en el lóbulo tiroideo izquierdo. Sonda enteral y otra radio-opaca con extremos distales en el fondo gástrico.

Impresión diagnóstica:
Condensación - atelectasia basal izquierda. Atelectasias subsegmentarias bibasales. Nódulo tiroideo.